Informe de TC de tórax

Hallazgos:
Árbol tráqueo-bronquial principal permeable. Como variante se observa la salida del bronquio del segmento apical del lóbulo superior derecho de forma independiente a de la carina. Posterior a la emergencia del cayado aórtico se observa una imagen sugerente rotura intimal limitada en aorta toracica, sin extension a resto de la aorta toracica. Los diámetros aórticos son: Anillo valvular: 2.4 cms Región sinusal. 3.5 cms Unión sinotubular: 3.0 cms Aorta ascendente: 3.5 cms Aorta descendente: 2.8 cms Arteria pulmonar: 2.7 cms Calcificaciones parietales en arco aórtico y arterias coronarias. Pulmones bien insuflados, sin imágenes de condensación. Pequeña opacidad lineal con una calcificación en el segmento apicoposterior del LSI, de aspecto cicatricial. Nódulos pulmonares calcificados de 4 mm, en los segmentos anterior del lóbulo superior derecho y superior del lóbulo inferior derecho. Nódulo pulmonar de 5 mm en el segmento apicoposterior del lóbulo superior izquierdo. No se observa derrame pleural. No se observa linfonodos mediastínicos aumentados de tamaño. Corazón de tamaño normal. No se observa derrame pericárdico.

Impresión:
Imagen sugerente de pequeña rotura intimal en el cayado aórtico. Se sugiere control. Nódulo pulmonar en el segmento apicoposterior del lóbulo superior izquierdo de características indeterminadas.